Tomografía computada de tórax

Descripción de hallazgos:
Árbol traqueo-bronquial principal permeable. Multiples nódulos centrolobulillares en vidrio esmerilado, predominantemente en ambos lóbulos inferiores y en menor cantidad en lóbulo medio y segmentos posterior del LSD, anterior del LSI y lingulares. Persiste el nódulo de 4 mm en el segmento superior del lóbulo inferior derecho (imagen 160) de aspecto indeterminado, sin cambios. Superficies pleurales y pericardio sin alteraciones. Corazón de tamaño normal. Grandes vasos mediastínicos de trayecto y calibre normales. No se observan linfonodos mediastínicos aumentados de tamaño. Esqueleto torácico sin lesiones traumáticas ni infiltrativas evidentes. Reservorio de quimioterapia en el tejido subcutáneo superficial al pectoral izquierdo, con catéter con el extremo en la vena braquiocefálico izquierdo distal. Nefrolitiasis bilateral.

Impresión:
Los hallazgos pulmonares descritos pueden estar en un contexto inflamatorio - infeccioso, posiblemente en contexto de de bronquiolitis infecciosa. Nódulo pulmonar derecho de aspecto indeterminado, estable. Nefrolitiasis bilateral.